TC de tórax
Hallazgos: Vía aérea principal permeable. Engrosamiento bronquial difuso, de predominio central. No se observan focos de condensación ni nódulos sospechosos. Enfisema centrolobulillar leve y paraseptal sustancial. Superficies pleurales y pericardio sin alteraciones. En particular no se identifica derrame pleural. Grandes vasos mediastínicos de tamaño conservado. Ateromatosis aórtica, de troncos supraaórticos y coronaria. Corazón de tamaño normal. Linfonodos mediastínicos de tamaño normal. Hernia hiatal por deslizamiento. Cambios degenerativos en columna dorsal. No se observan lesiones óseas destructivas en el esqueleto torácico.
Impresión diagnóstica: Enfisema pulmonar. Hernia hiatal.